TC de tórax
Descripción de hallazgos: Árbol traqueo-bronquial principal permeable. Pulmones sin imágenes de condensación ni nódulos sospechosos. Superficies pleurales y pericardio sin alteraciones. Corazón de tamaño normal. Grandes vasos mediastínicos de trayecto y calibre normales. No se observan linfonodos mediastínicos aumentados de tamaño. Remanente de tejido tímico en mediastino anterior, sin cambios Esqueleto torácico sin lesiones traumáticas ni infiltrativas. Reservorio de quimioterapia en región deltopectoral izquierda con catéter venoso subclavio izquierdo con extremo distal en vena cava superior.
Impresión: Examen sin evidencia de diseminación secundaria de primario conocido.